Informe de TC de tórax
Hallazgos: Tráquea, vía aérea central permeables. Pulmones poco insuflados. Persisten nódulos de 3 mm en LSD (imagen 43, 58) imagen de linfonodos adosado en LSD (imagen 59). Nódulo de 3 mm en LSI (imagen 20). No se observan nódulos pulmonares sospechosos. Opacidad basal posterior en ambos lóbulos inferiores de aspecto hipo ventilatorio, y que se resuelve a adquirir en prono. Aorta y arteria pulmonar de calibre normales, corazón de tamaño normal. Hipertrofia de morfología sigmoidea del septo interventricular de predominio basal. Ateroma parcialmente calcificado de la aorta torácica. No hay adenopatías mediastínicas. Reservorio subcutáneo en pared torácica superior izquierda con extremo distal del catéter en aurícula derecha.
Impresión: Nódulos pulmonares estables. Hipertrofia de VI.